HALLAZGOS: Examen técnicamente adecuado, con buena opacificación de la arteria pulmonar y sus ramas. No se observan defectos de llene en el árbol arterial pulmonar compatibles con trombos. Tronco de la arteria pulmonar de 26 mm de diámetro. Cámaras cardiacas de tamaño conservado, con relación VD/VI < 1. Grandes vasos mediastínicos sin alteraciones. No se observan linfonodos mediastínicos aumentados de tamaño. Leve ateromatosis aórtica. No se identifica derrame pleural. Pericardio sin alteraciones. Árbol traqueo-bronquial principal permeable. Leve engrosamiento bronquial difuso. Pulmones con opacidades parcheadas en vidrio esmerilado y condensaciones, bilaterales, de predominio periférico y que comprometen todos los lóbulos pulmonares. Algunas de ellas de forma redondeada. No se identifican nódulos pulmonares mayores de 5 mm de diámetro. Esqueleto torácico sin lesiones traumáticas ni infiltrativas evidentes
IMPRESIÓN DIAGNÓSTICA: Examen sin evidencias de tromboembolismo pulmonar. Neumonía multifocal con hallazgos altamente sugerentes de neumopatía por CoVID - 19. Leve ateromatosis aórtica.